Tomografía computada de tórax

Hallazgos:
Adecuada opacificación del tronco de la arteria pulmonar, sus ramas principales, lobares y segmentarias, sin identificarse defectos de llenado sugerentes de troboembolismo pulmonar. Tronco de la arteria pulmonar dilatado (de 3.5 cms). No hay dilatacion de arterias bronquiales. Corazón de tamaño normal, con adecuada relación entre las cámaras. Árbol tráqueo-bronquial principal permeable. Parénquima pulmonar sin alteraciones. No se evidencia derrame pleural ni neumotorax. engrosamiento pleural liso posterosuperior izquierdo. No se visualiza adenopatías mediastínicas.

Impresión diagnóstica:
Examen negativo para tromboembolismo pulmonar Signos de hipertension pulmonar